TC de tórax

Hallazgos:
Árbol traqueo bronquial principal permeable. No se observan focos de condensación. Discretas imágenes reticulares hacia los segmentos posteriores de ambos campos pulmonares, que puede estar en contexto por posición en decúbito supino. En el segmento superior del lóbulo inferior izquierdo se observa un nódulo sólido de 6 mm, sin cambios significativos con respecto a estudio previo y que no estaba presente en Septiembre del 2013. Persiste pequeña opacidad pulmonar subpleural de 4 mm, estable. No se observa derrame pleural. Grandes vasos mediastínicos de calibre normal. Tronco de la arteria pulmonar mide 23 mm y la aorta ascendente mide 26 mm. Linfonodos mediastínicos de tamaño normal, sin cambios. Silueta cardiaca de tamaño normal.

Impresión:
Nódulo pulmonar basal izquierdo, estable con respecto a examen previo.